Informe de TC de tórax
Hallazgos: Árbol tráqueo-bronquial principal permeable. Grandes vasos mediastínicos de trayecto y calibre normal. La aorta ascendente mide 40 mm y su porción descendente mide 30 mm. En la región del huso aórtico mide 40 mm El tronco de la arteria pulmonar mide 22 mm. Calcificaciones en pared aortica y coronarias. Pulmones bien insuflados, sin imágenes de condensación. Nódulo sólido de 4 mm, de bordes bien definidos en LID. No se observa derrame pleural. No se observa linfonodos mediastínicos aumentados de tamaño. Corazón de tamaño normal.
Impresión: Nódulo sólido en LID de aspecto indeterminado. Leve dilatación de aorta en porción ascendente y del huso aórtico. Aterosclerosis aórtica y coronaria.